TOMOGRAFÍA COMPUTADA DE TÓRAX

DESCRIPCIÓN DE HALLAZGOS:
Árbol traqueo-bronquial principal permeable. En segmento superior del lóbulo inferior derecho se observa un foco de opacidad en vidrio esmerilado asociado a engrosamiento y dilatación bronquial, con contenido endoluminal y algunas opacidades nodulares agrupadas peribronquiolares adyacentes. Pequeña opacidad focal en vidrio esmerilado peribronquial e irregular en língula (imagen 128) que en su conjunto mide aproximadamente 9 mm. Opacidad nodular peribronquial de 2 mm en segmento basal lateral del lóbulo inferior izquierdo (imagen 209). Múltiples nódulos sólidos en el segmento apicoposterior del lóbulo superior izquierdo, algo agrupados y que miden entre 2 y 8 mm (el mayor en imagen 47). También se identifican numerosos nódulos sólidos en el segmento apical y posterior de lóbulo superior derecho, de entre 2 y 6 mm (el mayor en imagen 37). Otros nódulos sólidos aislados de 5 mm en segmento basal posterior del lóbulo inferior derecho (imagen 180), de 6 mm en segmento posterior del LSD (imagen 130). Superficies pleurales y pericardio un sin alteraciones. Corazón de tamaño normal. Grandes vasos mediastínicos de calibre conservado. No se observan linfonodos mediastínicos ni axilares aumentados de tamaño. Esqueleto torácico sin lesiones traumáticas ni destructivas evidentes. Cambios degenerativos dorsolumbares.

IMPRESIÓN:
Múltiples nódulos sólidos bilaterales en ambos lóbulos superiores, de naturaleza indeterminada. Considerar dentro de las posibilidades un origen inflamatorio infeccioso o compromiso secundario. Se sugiere controlar en 6 a 8 semanas. Foco de opacidad en vidrio esmerilado en el lóbulo inferior derecho y otro pequeño en língula, posiblemente de origen inflamatorio infeccioso, aunque no es posible descartar un origen neoplásico. Nódulos sólidos aislados de naturaleza indeterminada.